Antecedentes de Ca de colon etapa IV tratado con quimioterapia. Metástasis hepáticas. Se dispone de angiotomografía computada de mayo del 2018. Hallazgos. Tráquea y bronquios principales de calibre normal, permeables. Persisten bronquiectasias cilíndricas en el lóbulo superior derecho, lóbulo medio, língula y segmentos basales de ambos lóbulos inferiores, con tapones mucosos. También persisten densidades nodulares centrolobulillares mal definidas prácticamente en todos los segmentos pulmonares, especialmente en el lóbulo superior derecho y en la base izquierda, con pequeños focos de relleno alveolar periféricos, sin variaciones. No se observa nódulos de carácter sospechoso. Patrón de atenuación en mosaico de perfusión difuso. Superficies pleurales lisas, sin derrame. Corazón de tamaño normal. Calcificaciones coronarias. Arteria pulmonar de calibre conservado. Aorta de calibre y trayecto normales, con placas de ateroma calcificadas parietales. Catéter de quimioterapia con extremo distal en la unión cavo atrial. No se han agregado adenopatías en mediastino. No se han agregado lesiones óseas destructivas. Gran hernia hiatal, con ascenso del fondo y parte del cuerpo gástrico al tórax.
Impresión: Examen sin evidencias de compromiso metastásico por su enfermedad base. Bronquiectasias y cambios inflamatorios de vía aérea pequeña bilaterales sin variación. Hernia hiatal. Ateromatosis aortocoronaria.